TC de tórax

Hallazgos:
Árbol traqueo-bronquial principal permeable. Parénquima pulmonar sin imágenes de condensación ni nódulos sospechosos. Finas líneas atelectásicas bibasales. Superficie pleural y pericardio sin alteraciones. Corazón de tamaño normal. Grandes vasos mediastínicos de trayecto y calibre normales. No se observa linfonodos mediastínicos mayores de 10 mm. Esqueleto torácico sin lesiones destructivas ni infiltrativas evidentes. Calcificación en región axilar izquierda. En segmentos visibles del abdomen se identifican divertículos colónicos, sin signos de complicación.

Impresión:
Estudio torácico sin hallazgos patológicos Diverticulosis colónica.